Informe de TC de tórax
Hallazgos: Se obtiene adecuado contraste a nivel de arteria pulmonar. Existe defecto de llene endoluminal de arteria interlobar y ramas segmentarias basales del LID y segmentaria anterior del LSD. Ambos defectos de llene compatibles con trombos. El diámetro de la arteria pulmonar es de calibre normal, mide 24 mm. La relación entre el diámetro del ventrículo derecho y el diámetro del ventrículo izquierdo es menor a 1, tampoco se ve desviación del tabique interventricular hacia la izquierda. Aorta de trayecto y calibre normales con calcificaciones parietales. Calcificaciones de arterias coronarias. Cavidades cardíacas de características habituales. Engrosamiento del interstício peribroncovascular perihiliar asociado a engrosamiento septal en forma bilateral. No observo linfonodos mediastinicos aumentados de tamaño. Tráquea y bronquios principales permeables. Moderado derrame pleural a derecha, asociado a condensación atelectásica. Derrame intracisural a izquierda. Sonda enteral en esófago.
Impresión: Tromboembolismo pulmonar agudo en arteria interlobar y ramas segmentarias a derecha. Signos de congestión pulmonar. Moderado derrame pleural a derecha, asociado a condensación atelectásica.